TC de tórax

Hallazgos:
Examen técnicamente adecuado, con buena opacificación de la arteria pulmonar y sus ramas. No se observa defectos de llene en el árbol arterial pulmonar compatibles con trombos. Tronco de la arteria pulmonar de 27 mm de diámetro. Cámaras cardiacas de tamaño conservado, con relación VD/VI < 1. Restantes vasos mediastínicos sin alteraciones. Linfonodos su aórtico de 10 mm. Linfonodos hiliares de hasta 8 mm a derecha. No se observa derrame pleural. Pericardio sin alteraciones. Árbol traqueo-bronquial principal permeable. Foco de condensación periférico con áreas de densidad líquida y una cavitación central, ubicado en segmento apicoposterior del lóbulo superior izquierdo. Esqueleto torácico sin lesiones traumáticas ni infiltrativas evidentes.

Impresión:
Examen sin evidencias de tromboembolismo pulmonar. Foco de condensación cavitado en lóbulo superior izquierdo, que puede ser de origen inflamatorio o neoplásico.